Informe de TC de tórax

Descripción de hallazgos:
Tráquea y bronquios centrales permeables. Nódulo espiculado, de 13 mm de diámetro en el límite entre los segmentos ápico-posterior y anterior del lóbulo superior izquierdo. Extenso foco de consolidación lobar inferior izquierdo con una calcificación en su espesor, asociado a edema y líquido laminar en la pleura adyacente, en el espesor de esta consolidación se reconoce broncograma mucoso. Aorta torácica de calibre normal con extensa calcificación parietal y tortuosa. Arteria pulmonar de calibre normal, permeable. Corazón de tamaño normal. Derrame pericárdico laminar. Adenopatía mediastínica en región aortopulmonar de 9 mm, y subcarinal, con un diámetro menor de 15 mm. Mínimo derrame pleural basal derecho con condensación atelectásica asociada.

Impresión diagnóstica:
Nódulo de aspecto sospechoso del lóbulo superior izquierdo. Adenopatías mediastínicas. Gran consolidación lobar en lóbulo inferior izquierdo. Leve derrame pleural bilateral.